Antecedentes:
Neumonía grave. Distress respiratorio.

Descripción de hallazgos:
Tráquea y bronquios: Tubo traqueal bien situado. Parénquima. Focos de condensación en los lóbulos inferiores de distribución preferentemente peribronquial. En el resto del parénquima aumento atenuación en vidrio esmerilado. Quiste del espacio aéreo aislado en el lóbulo inferior izquierdo. Pleural: Normal. Aorta torácica y arteria pulmonar de calibre conservado. Vía venosa en vena cava superior. Corazón normal. Linfonodos hiliares y mediastínicos normales. Esófago sin alteraciones. Sonda enteral. Estructura ósea: Sin hallazgos. Pared torácica: Sin hallazgos.

Impresión:
Focos de condensación en los lóbulos inferiores no específicos, y extenso vidrio esmerilado inflamatorio bilateral.